Informe de TC de tórax

Hallazgos:
Examen técnicamente adecuado, con buena opacificación de la arteria pulmonar y sus ramas. No se identifican defectos de llene en el árbol arterial sugerentes de trombos. Nódulo espiculado 26 mm en segmento basal lateral del lóbulo inferior izquierdo con retracción y engrosamiento del plano cisural, que determina además amputación de una pequeña rama subsegmentaria de la arteria pulmonar. Atelectasia lingular asociada a imagen quística aérea de 18 mm en continuidad con el lumen bronquial, que probablemente corresponda a una bronquiectasia. No se identifican imágenes de condensación ni otros nódulos pulmonares mayores de 5 mm. Leve enfisema centrolobulillar, mayor en lóbulos superiores. No se observa derrame pleural. Corazón de tamaño normal. Pericardio sin alteraciones. Calcificación en arterias coronarias y en plano valvular aórtico. Ateromatosis aórtica, con algunas placas hipodensas de superficie irregular en aorta descendente. Tráquea y bronquios permeables, con secreciones traqueobronquiales bilaterales. Pequeñas adenopatías hiliares bilaterales de hasta 11 mm. No se observan otros linfonodos mayores de 10mm en mediastino. Reservorio de quimioterapia pectoral izquierdo con extremo distal del catéter en vena braquiocefálica. Lesiones óseas escleróticas en cuerpos vertebrales dorsales, en algunos arcos costales bilaterales y en escapula izquierda.

Impresión:
Examen sin evidencias de tromboembolismo pulmonar. Nódulo espiculado en lóbulo inferior izquierdo, acorde con antecedente de neoplasia primaria conocida. Leve enfisema pulmonar. Ateromatosis aortocoronaria. Adenopatías hiliares bilaterales. Múltiples lesiones óseas en esqueleto torácico de carácter secundario.